TOMOGRAFÍA COMPUTADA DE TÓRAX
HALLAZGOS: Arbol traqueo-bronquial principal permeable. Parénquima pulmonar sin imágenes de condensación ni nódulos mayores de 3 mm. No se observan linfonodos mediastínicos aumentados de tamaño. Corazón de tamaño normal. Pericardio sin alteraciones. Grandes vasos mediastínicos de trayecto y calibre normales, permeables. No se observa derrame pleural. Esqueleto torácico sin evidencias de lesión destructiva.
IMPRESIÓN DIAGNÓSTICA: Examen sin evidencias de diseminación torácica.